Tomografía computada de tórax
Hallazgos: Se obtuvo buena opacificación del tronco y las ramas de la arteria pulmonar. Se observan defectos de llenado sugerentes de trombos, en forma parcial de rama pulmonar izquierda, con extensión a rama lobar inferior y segmentarias basales. A derecha trombosis de rama pulmonar derecha, lobar superior e interlobar y segmentarias basales inferiores. Calibre del tronco de la arteria pulmonar alcanza 2,8 cm. La relación entre el diámetro del ventrículo derecho y el ventrículo izquierdo es menor a 1. No se observa derrame pericárdico ni derrame pleural. A nivel del parénquima pulmonar no observo focos de condensación. El calibre de las arterias bronquiales se encuentra dentro de lo normal.
Impresión diagnóstica: Tromboembolismo pulmonar masivo bilateral.